TC DE TÓRAX
HALLAZGOS: Examen técnicamente adecuado, con buena opacificación de la arteria pulmonar y sus ramas. Se observa un defecto de llene central en la rama de la arteria pulmonar para el segmento basal ánteromedial del LII. Defecto de llene excéntrico en la rama de la arteria pulmonar para el LID. Tronco de la arteria pulmonar de 32 mm de diámetro. Corazón aumentado de tamaño a expensas de crecimiento de las cavidades derechas. Ateromatosis coronaria. Grandes vasos mediastínicos de calibre y trayecto normales. Ateromatosis aórtica y de troncos supraaórticos. No se observan linfonodos mediastínicos aumentados de tamaño. Linfonodos subcarinales e hiliares derechos calcificados. Superficies pleurales y pericardio sin alteraciones. Árbol traqueo-bronquial principal permeable. Bronquiectasias varicosas en el segmento apical del LSD. Pequeños focos de condensación en el segmento superior del LID. Bandas atelectásicas de aspecto residual bibasales y en lóbulo medio. No se observan nódulos mayores de 4 mm. Esqueleto torácico sin lesiones traumáticas ni infiltrativas evidentes. Hernia hiatal por deslizamiento. Nódulos tiroideos bilaterales.
IMPRESIÓN: Tromboembolismo pulmonar agudo segmentario izquierdo, sin signos de sobrecarga ventricular. Tromboembolismo pulmonar de aspecto no reciente lobar derecho. Bronquiectasias apicales derechas. Cardiomegalia. Ateromatosis aórtica y coronaria. Nódulos tiroideos bilaterales que se sugiere estudiar en forma dirigica con ecografía. Hernia hiatal por deslizamiento.